TC DE TÓRAX
HALLAZGOS: Árbol tráqueo-bronquial principal permeable. Pulmones bien insuflados, sin imágenes de condensación. Imagen nodular con densidad en vidrio esmerailado, de borde mal definido, localizada en el segmento posterior del LSD, de 8 mm. Se identifican dos pequeños nódulos en el segmento basal lateral del LII de 4 y 5 mm respectivamente, de naturaleza indeterminada. Grandes vasos mediastínicos de trayecto y calibre normal. Como variante anatómica se observa arteria vertebral izquierda originada en el arco aórtico. Ateromatosis cálcica del arco aórtico y aorta descendente. No se observa linfonodos mediastínicos aumentados de tamaño. No se observa derrame pleural ni pericárdico. Corazón de tamaño normal. Espondilosis dorsal. No se identifican lesiones óseas destructivas en el esqueleto torácico. Colelitiasis como hallazgo incidental.
IMPRESIÓN: Nódulo subsólido en el segmento posterior del LSD, que se sugiere controlar. Pequeños nódulos pulmonares izquierdos de naturaleza indeterminada. Ateromatosis cálcica aórtica. Colelitiasis.